Descripción de hallazgos: Artefacto de movimiento. Tráquea y bronquios principales permeables. Han disminuido las opacidades en vidrio esmerilado y condensación bilaterales. Opacidades de relleno alveolar en segmento posterior del lóbulo superior derecho y en segmento superior del lóbulo inferior ipsilateral, más condensante que en el estudio previo. Múltiples quistes bilaterales de forma irregular, algunos de los cuales presentan pared levemente engrosada, aunque de menor grosor que en estudio previo, de predominio en lóbulos superiores de distribución peribroncovascular y periférica. Incontables opacidades nodulares difusas centrolobulillares bilaterales, algunos con patrón de árbol en brote de predominio basal. No se observan nódulos sospechosos. Leve neumotórax derecho con tubo de drenaje pleural con extremo a nivel de la línea media en tercio medio del tórax. No se observa derrame pleural. Leve neumomediastino. Corazón de tamaño normal. Ateromatosis calcificada coronaria y aórtica. Grandes vasos mediastínicos de calibre y trayecto normal. No se observan linfonodos mediastínicos mayores de 10 mm. Imágenes de aspecto erosivo en articulaciones esternoclavicular izquierda, con aumento de la amplitud del espacio articular, sin cambios significativos al comparar con estudio anterior Mínimo enfisema de partes blandas en pared anterolateral derecha del tórax.
Impresión diagnóstica: Leve neumotórax derecho. Leve neumomediastino. Disminución del compromiso pulmonar al comparar con estudio previo. Aparición de focos de condensación en el segmento posterior del lóbulo superior derecho y superior del inferior derecho, que no estaba presente en estudio anterior. Signos de artritis esternoclavicular. Ateromatosis aórtica y coronaria.